Informe de TC de tórax
Descripción de hallazgos: Vía aérea principal permeable. Atelectasia cicatricial completa de lóbulo superior izquierdo. Algunas bandas parenquimatosas retractiles de aspecto residual en vértice derecho. Pulmones sin imágenes de condensación. Nódulos pulmonares bilaterales, menores de 5 mm. algunos de ellos calcificados. Leve enfisema centrilobulillar. Engrosamiento pleural asociado a placas pleurales calcificadas en relación a lóbulo superior, medio e inferior del pulmón derecho. No se observa derrame pleural. Corazón de tamaño aumentado. Gruesa calcificación que compromete el aspecto lateral e inferior del anillo valvular mitral, y penetra miocardio a nivel de la pared anterior, llegando hasta la superficie epicárdica a este nivel. Grandes vasos mediastínicos son de trayecto y calibre normal. Placas calcificadas en aorta ascendente, arco aórtico, aorta descendente. Calcificación leve de la válvula aórtica, y arterias coronarias. No observo adenopatías mediastínicas por criterio de tamaño. No se observan lesiones de aspecto infiltrativo en esqueleto torácico.
Impresión: Sin evidencia de diseminación torácica. Atelectasia cicatricial del lóbulo superior izquierdo, granulomas pulmonares calcificados y placas pleurales calcificadas a derecha, probablemente secuela de enfermedad granulomatosa antigua. Degeneración caseosa de anillo mitral, asociada a calcificación tras mural del miocardio en pared anterior del VI. Leve enfisema pulmonar